Informe de TC de tórax

Hallazgos:
Tráquea y bronquios principales permeables. Persisten múltiples opacidades pulmonares de relleno alveolar y en vidrio esmerilado en ambos campos, predominando en las bases. Estas opacidades han aumentado levemente en densidad y tamaño, a modo de ejemplo, con respecto a examen previo, aquella que se describió en el segmento basal posterior del lóbulo inferior derecho ha confluido con otra opacidad adyacente, por lo que resulta difícil de medir, su diámetro longitudinal es de aproximadamente 4,3 cm, la que se describió en el segmento anteromedial del lóbulo inferior izquierdo persiste de 4 cm. No se han agregado adenopatías mediastínicas. Corazón y grandes vasos de calibre y trayecto normal. No hay derrame pleural ni pericárdico. No observo lesiones óseas.

Impresión:
Control de neoplasia pulmonar diseminada, con aumento de tamaño y densidad de las opacidades pulmonares.